TC de tórax
Hallazgos: Examen técnicamente limitado, con artefacto de movimiento respiratorio, mayor en las bases. Árbol traqueo-bronquial principal permeable, con algunas secreciones en la tráquea. Pulmones sin focos de condensación. Nódulos pulmonares sólidos bilaterales de distribución aleatoria, los de mayor tamaño de 15 mm en el segmento anterior de lóbulo superior derecho (imagen 99) y en el segmento basal posterior del lóbulo inferior derecho (imagen 162), algunos cavitados. No se observa derrame pleural. Corazón de tamaño normal. Pericardio sin alteraciones. Grandes vasos mediastínicos de trayecto y calibre normales. Placas ateromatosas calcificadas en aorta. No se observan adenopatías mediastínicas. Esqueleto torácico sin evidencia de lesiones traumáticas ni destructivas. Glándula tiroides aumentada de tamaño, con nódulos bilaterales.
Impresión diagnóstica: Nódulos pulmonares bilaterales de aspecto metastásico. Ateromatosis aórtica. Bocio nodular.